DESCRIPCIÓN DE HALLAZGOS: Arteria pulmonar permeable y de calibre norma al igual que ramas principales y segmentarias Aorta permeable y de calibre conservado Traquea y bronquios principales permeables. Campos pulmonares sin imagenes de condensaciones, con fenómenos atelectasicos basales No se observa derrame pleural. Corazón de tamaño normal. No hay derrame pericardio . Incidentalmente se observa vesícula distendida de pared engrosada y con cambios inflamatorios perivesiculares.
IMPRESIÓN DIAGNÓSTICA: Examen negativo para TEP ni disección Hallazgos compatibles con Colecistitis aguda. Correlacionar con antecedentes clínicos